Informe de TC de tórax

Hallazgos:
Tráquea y bronquios principales permeables. Pulmones parcialmente insuflados, de volumen y arquitectura normales. Nódulo de 6 mm en lóbulo superior derecho (imagen 64). Nódulo subpleural de 3 mm en lóbulo superior derecho (imagen 36). Corazón de tamaño normal, leve derrame pericárdico. Moderada calcificación de la aorta torácica y arterias coronarias. No se demostró adenopatías mediastínicas en este estudio no contrastado.

Impresión:
Nódulos pulmonares de aspecto indeterminado. Leve derrame pericárdico. Ateromatosis aortocoronaria.